Descripción de hallazgos: Árbol traqueo-bronquial principal permeable. Escasas secreciones bronquiales en tráquea y en bronquio principal derecho. Pulmones adecuadamente insuflados. En el lóbulo superior izquierdo, en el segmento lingular, se observa una masa - condensación, de 49 x 40 mm, adyacente a la cisura mayor, y que contacta a la pared torácica sin signos sugerentes de infiltración . Nódulo subsólido de 5 mm de diámetro ( imagen 151) en el segmento lingular inferior. Nódulo sólido de 8 mm de diámetro (imagen 82) en el segmento apical del lóbulo superior derecho. Superficies pleurales y pericardio sin alteraciones. Corazón de tamaño normal. Grandes vasos mediastínicos de trayecto y calibre normales. Ateromatosis aórtica, coronaria y de troncos supraaórticos. No se observan linfonodos mediastínicos aumentados de tamaño. Linfonodos calcificados paratraqueal inferior e hiliares derechos. Esqueleto torácico con cambios degenerativos en columna tóraco-lumbar. No se observan lesiones destructivas de aspecto agresivo. Hernia hiatal moderada.
Impresión: Masa-condensación en el lóbulo superior izquierdo, que puede corresponder a origen neoplásico o inflamatorio-infeccioso. Nódulos pulmonares bilaterales. Hernia hiatal moderada. Ateromatosis aórtica, coronaria y de troncos supraaórticos.